HALLAZGOS:
Vía aérea principal permeable. Bandas pleuroparenquimatosas gruesas con material de sutura en el ápice pulmonar derecho, de aspecto postquirúrgico. Nódulo subsólido que contacta y retrae la cisura en el segmento lingular de 17 mm, sin cambios (imagen 188). Nódulo subsólido parcialmente cistoídeo, de 15 mm en el segmento anterior de lóbulo superior izquierdo, sin cambios (imagen 105). Nódulo subsólido de 5 mm en el segmento anterior del lóbulos superior izquierdo y en el segmento superior del lóbulo inferior izquierdo, estables (imagen 91). Nódulos sólidos menores de 4 mm bilaterales, algunos calcificados, sin cambios. No se observa derrame pleural. Grandes vasos mediastínicos de calibre conservado. Calcificaciones parietales aórticas. Corazón de tamaño conservado. Calcificaciones coronarias. No se observa derrame pericárdico. No se identifica adenopatías mediastínicas. Quistes exofíticos renales derechos de 16 y 50 mm, sin cambios. Calcificación puntiforme en el seno renal derecho. Esqueleto torácico sin lesiones infiltrativas. Espondilosis dorsal multisegmentaria.

IMPRESIÓN DIAGNÓSTICA:
Nódulos pulmonares sólidos y subsólidos, estables. Ateromatosis aortocoronaria. Quistes renales derechos.